Informe de TC de tórax

Hallazgos:
Árbol traqueo-bronquial principal permeable. El compromiso pulmonar bilateral ha disminuido significativamente, ahora corresponde a tenue vidrio esmerilado parcheado de predominio periférico y basal y a algunas bandas parenquimatosas, sin condensaciones, sólo ha aparecido un foco de vidrio esmerilado pequeño en el segmento anterior del lóbulo superior izquierdo (imagen 143). No se han agregado nódulos pulmonares ni focos de condensación. Trazas de enfisema centroacinar. Superficies pleurales y pericardio sin alteraciones. Corazón de tamaño normal. Calcificaciones en arteria coronaria descendente anterior. Grandes vasos mediastínicos de calibre conservado. Escasa ateromatosis aórtica. Catéter venoso de inserción periférica izquierdo con extremo distal en vena cava superior. Timo, adenopatías axilares y cervicales de similar tamaño en este control. Lesión lítica de márgenes escleróticos en el aspecto anterior de cuerpo vertebral de T1, sin cambios.

Impresión:
Disminución del compromiso pulmonar multifocal. Resto del estudio sin cambios significativos.